Informe de TC de tórax
Hallazgos: Árbol tráqueo-bronquial principal permeable. No se observan nódulos mayores de 3mm. Atelectasia y condensación lingular. Leve derrame pleural izquierdo asociado a bandas atelectásicas en segmentos basales del lóbulo inferior izquierdo. Área de aparente engrosamiento pleural focal en aspecto anterior del hemitórax izquierdo con algunos signos de edema del tejido adiposo epicárdico. Grandes vasos mediastínicos de trayecto y calibre normal. Linfonodos paratraqueales inferiores izquierdos de hasta 10mm. Adenopatías en relación a cadena mamaria interna, paracardiacas e hiliares izquierdas. Corazón de tamaño normal.
Impresión diagnóstica: Leve derrame pleural izquierdo asociado a bandas atelectásicas en segmento basal posterior del lóbulo inferior izquierdo. Foco de condensación y atelectasia lingular. Adenopatías hiliares y mediastinicas izquierdas.